Hallazgos: Examen técnicamente limitado por movimiento respiratorio. Adecuado contraste de arteria pulmonar y ramas principales. Defectos de llene en ramas subsegmentarias de lóbulo superior e inferior derecho y de lóbulo inferior izquierdo compatibles con trombos. Arteria pulmonar a nivel de la bifurcación de calibre normal, mide 20 mm. Cámaras cardiacas de tamaño normal, sin desviación septal. Relación VD/VI menor a 1. Leve cantidad de líquido pericárdico. Aorta de calibre normal. No se observa linfonodos mediastínicos aumentados de tamaño. Árbol tráqueo-bronquial principal permeable. No se observa focos de condensación. Engrosamiento del intersticio axial bilateral, de predominio central. Tenues opacidades en vidrio esmerilado pulmonares bilaterales de distribución en parche. Opacidades alveolares bibasales de aspecto atelectásico. No se observa derrame pleural ni neumotórax. Aumento de tamaño de glándula tiroides. Pequeña hernia hiatal por deslizamiento.
Impresión: Tromboembolía pulmonar subsegmentaria bilateral, sin signos de sobrecarga ventricular derecha. Signos de edema intesticial pulmonar leve. Leve derrame pericárdico. Bocio.